Informe de TC de tórax

Hallazgos:
Árbol tráqueo-bronquial principal permeable. Grandes vasos mediastínicos de trayecto y calibre normal. Pulmones bien insuflados, sin imágenes de condensación ni nódulos mayores de 3 mm. No se observa derrame pleural. Linfnodos mediastínicos e hiliares aumentados en número, levemente aumentados de tamaño. Linfonodos paracardiacos levemente aumentados de tamaño. Linfonodos cervicales y axilares aumentados de tamaño de hasta 13 mm de diámetro menor. Corazón de tamaño normal. Hernia hiatal por deslizamiento. Pequeña hernia de Bochdalek bilateral con contenido adiposo.

Impresión:
Adenopatías hilares, mediastínicas, cervicales y axilares.